Informe de TC de tórax
Descripción de hallazgos: Árbol traqueobronquial principal permeables. Atelectasias subsegmentarias en los segmentos basales posteriores, medial del lóbulo medio y lingular superior. No se observa imágenes de condensación, ni nódulos pulmonares. Superficies pleurales sin alteraciones. Moderada cantidad de líquido pericárdico. Corazón de tamaño normal. Grandes vasos mediastínicos de trayecto y calibre conservados. Tenues placas de ateroma parcialmente calcificadas a nivel del arco aórtico. No se observa linfonodos mediastínicos aumentados de tamaño. No se observa lesiones óseas traumáticas ni infiltrativas. Clips quirúrgicos en el lecho vesicular. Pequeña hernia hiatal por deslizamiento.
Impresión: Examen sin evidencias de diseminación torácica secundaria. Moderada cantidad de líquido pericárdico. Atelectasias subsegmentarias bilaterales. Ateromatosis aortica, Pequeña hernia hiatal por deslizamiento.